Hallazgos: Vía aérea principal permeable. No se observa focos de condensación. Persisten nódulos sólidos en el segmento apical del lóbulo superior derecho, mide 3 mm (imagen 79). No han aparecido otros nódulos pulmonares. Superficies pleurales y pericardio sin alteraciones. Corazón de tamaño normal. Grandes vasos mediastínicos de calibre y trayecto normales. El tronco de la arteria pulmonar mide 25 mm. No se observa adenopatías mediastínicas. No se identifican lesiones óseas traumáticas ni infiltrativas. Reservorio de quimioterapia en tejido celular subcutáneo de la región pectoral izquierda. Catéter venoso con su extremo distal en la vena cava superior. Fracturas costales izquierdas.
Impresión: Control de nódulo pulmonar de naturaleza indeterminada, sin cambios significativos respecto a estudio previo.